Tomografía computada de tórax

Descripción de hallazgos:
En el territorio vascular pulmonar no se observan defectos de llene que sugieran tromboembolismo. El tronco de la arteria pulmonar principal mide 31 mm. La relación ventrículo derecho-ventrículo izquierdo es igual a 1. Linfonodos mediastínicos levemente aumentados de tamaño. Aorta torácica de calibre normal. Arterio-esclerosis aórtica y de arterias coronarias. Extensa fibrosis pulmonar compatible con UIP.

Impresión diagnóstica:
Examen sin hallazgos sugerentes de tromboembolismo pulmonar. Fibrosis pulmonar extensa.